Informe de TC de tórax
Antecedentes: Ca cérvico-uterino en control, recidiva vaginal. Fístula rectovaginal con colostomía. Se dispone tomografía computada del 29 de abril del 2019 para comparar.
Hallazgos: Tráquea y bronquios principales permeables. Pequeños nódulos pulmonares menores de 5mm en segmento superior y basal lateral del lóbulo inferior derecho que no han variado respecto del control previo. No se han agregado nuevos nódulos ni imágenes de condensación. No se observa derrame pleural ni pericárdico. Corazón de tamaño normal. Arteria pulmonar de calibre conservado. Aorta de calibre y trayecto normales. Tejido tímico en mediastino anterior, sin variación. Se ha retirado el reservorio de quimioterapia. No se han agregado adenopatías en mediastino. Discreto aumento de tamaño de algunos linfonodos axilares derechos, con el de mayor tamaño de 8 mm. No se identifican lesiones óseas destructivas en esqueleto torácico. Aumento difuso de la glándula tiroides.
Impresión: Pequeños nódulos pulmonares derechos estables. Discreto aumento de tamaño de linfonodos axilares derechos.